Hallazgos:
Examen limitado por artefacto de movimiento respiratorio. Buena opacificación de la arteria pulmonar y de sus ramas segmentarias. No se observan defectos de llene en el árbol arterial pulmonar principal compatibles con trombos. Tronco de la arteria pulmonar de 25 mm de diámetro. Cámaras cardiacas de tamaño conservado, con relación VD/VI < 1. Grandes vasos mediastínicos de calibre y trayecto normales. Placas calcificadas parietales. No se observan linfonodos mediastínicos aumentados de tamaño. Superficies pleurales y pericardio sin alteraciones. Árbol traqueo-bronquial principal permeable, con engrosamiento difuso parietal. Pulmones hipo insuflados, can bandas atelectásicas subsegmentarias bibasales. Opacidades en vidrio esmerilado difuso de distribución parcheada, con engrosamiento septal difuso y algunas opacidades nodulares pulmonares bilaterales, de predominio basal y subpleural, mayor a derecha, que miden hasta 10 mm. Esqueleto torácico sin lesiones traumáticas ni infiltrativas evidentes.

Impresión:
Examen sin evidencias de tromboembolismo pulmonar. Opacidad en vidrio esmerilado parchado con patron en mosaico de perfusión que impresiona reflejar enfermedad de vía aérea pequeña. Opacidades nodulares pulmonares bilaterales subpleurales, considerar de origen inflamatorio-infeccioso. Se sugiere controlar. Ateromatosis aórtica.